Descripción de hallazgos: Tráquea y ambos bronquios principales permeables. Los pulmones persisten marcadamente hipo insuflados, con múltiples atelectasia planas en ambas bases, en los segmentos basales del lóbulo inferior izquierdo han progresado signos de relleno alveolar, actualmente configura una franca consolidación, asociada a impactación mucosa bronquial. Derrame pleural laminar. Leve derrame pericárdico el cual ha disminuido con respecto a estudio previo, con realce lineal difuso de las hojas pericárdicas. Poliadenopatías, en ambas cadenas mamarias internas, epipericárdicas, y en el mediastino subcarinal, sin variaciones significativas. Corazón de tamaño normal, aorta y arteria pulmonar de calibre conservado.
Impresión: Condensación del lóbulo inferior izquierdo. Marcada disminución de volumen pulmonar, atelectasias bibasales. Signos de pericarditis, disminución del derrame pericárdico respecto a estudio previo. Leve derrame pleural bilateral. Poliadenopatías según lo descrito.